Tomografía computada de tórax

Hallazgos:
El árbol tráqueo bronquial principal se observa permeable. Patrón reticular de engrosamiento septal bilateral simétrico, de predominio periférico y de lóbulos superiores, con pequeñas bronquiectasias cilíndricas. Ateromatosis calcica aórtica y coronaria. Corazón de tamaño normal. No observo derrame pericárdico ni derrame pleural. No observo linfonodos mediastínicos aumentados de tamaño.

Impresión:
Los hallazgos descritos pudiesen corresponder a cambios fibróticos incipientes en ambos lóbulos superiores.